Tomografía computada de tórax
Hallazgos: Se obtuvo buena representación del tronco y las ramas de la arteria pulmonar. No se observan defectos de llenado sugerentes de trombos. Calibre del tronco de la arteria pulmonar alcanza 2,1 cm. Ambas ramas de las arterias pulmonares impresionan aumentadas de calibre. Múltiples calcificaciones parietales aórticas, algunas de ellas calcificadas. Aumento del tamaño cardiaco. No se observa derrame pericárdico ni derrame pleural. A nivel del parénquima pulmonar no observo focos de condensación. El calibre de las arterias bronquiales se encuentra dentro de lo normal.
Impresión: Examen negativo para TEP.